Informe de TC de tórax

Hallazgos:
Vía aérea principal permeable. No se observa focos de condensación ni nódulos pulmonares de morfología sospechosa. Trazas de enfisema centrolobulillar.. Muy tenues densidades micronodulares centrolobulillares en vidrio esmerilado en el lóbulo medio. Grandes vasos mediastínicos permeables. Corazón de tamaño normal, leve cantidad líquido pericárdico. No se observa derrame pleural. Adenopatías supraclaviculares, la mayor a izquierda de 33 mm en su eje mayor, determina compresión parcial de la vena yugular interna. Algunos linfonodos hiliares y mediastínicos, no mayores de 10 mm. No se observa lesiones óseas destructivas.

Impresión:
Tenue vidrio esmerilado en el lóbulo medio, que puede ser de origen inflamatorio. Adenopatías supraclaviculares. Leve derrame pericárdico.